Tomografía computada de tórax
Antecedentes: Neoplasia renal. Control. Se compara con tomografía de 23 de noviembre de 2017.
Descripción de hallazgos: Tráquea y bronquios permeables. No se observan focos de condensación. Persisten la opacidades nodulares pulmonares sin cambios de tamaño ni morfología. No han aparecido otras alteraciones en el parénquima pulmonar. Superficies pleurales normales. Aorta torácica de corazón y grandes vasos sin cambios. Linfonodos hiliares y mediastínicos de tamaño normal. Esófago moderadamente distendido, de pared fina y con líquido en su interior. Pequeña hernia hiatal. Estructura ósea sin lesiones destructivas o infiltrativas.
Impresión: Nódulos pulmonares sin cambios.